TC de tórax
Hallazgos: Tráquea y bronquios principales permeables. Parénquima pulmonar parcialmente insuflado, fina banda atelectasia del lóbulo medio y língula. Corazón tamaño normal, prótesis biológica de la válvula aórtica sin evidencia de complicación. Linfonodos mediastínicos con diámetro inferior a 10 mm. No hay alteración de la pleura, ni el pericardio. Sutura de alambre del esternón sin evidencia de complicación. Placa de ateroma de superficie regular en el arco aórtico. No se demostró lesiones óseas destructivas.
Impresión: Ateromatosis aórtica.